INFORME DE TC DE TÓRAX

ANTECEDENTES:
CA de colon. Control.

DESCRIPCIÓN DE HALLAZGOS:
Tráquea y bronquios permeables, de calibre normal. Parénquima pulmonar sin focos de condensación o nódulos sospechosos. No se observa derrame pleural. Aorta torácica y tronco de la arteria pulmonar de calibre normal. Corazón de tamaño normal. No se observan adenopatías hiliares o mediastínicas. Hernia hiatal por deslizamiento. Estructura ósea sin lesiones.

IMPRESIÓN DIAGNÓSTICA:
Examen sin hallazgos sugerentes de diseminación secundaria en el tórax.